Hallazgos: Vía aérea principal permeable. Pequeño tráqueocele póstero lateral derecho. No se observa focos de condensación ni nódulos mayores de 4 mm. Tenue patrón de atenuación en mosaico pulmonar bilateral, que se acentúa en cortes en expiración. Leve engrosamiento de las paredes bronquiales bilateral, mayor en los lóbulos inferiores. No se observa derrame pleural ni neumotórax. Grandes vasos mediastínicos de calibre y trayecto conservados, con algunas placas de ateroma parietales aórticas y en troncos supraaórticos. Corazón de tamaño normal. Linfonodos mediastínicos de tamaño normal. Calcificaciones gruesas mamarias bilaterales, posiblemente fibroadenomas calcificados. Calcificaciones en arterias coronarias.
Impresión: Ateromatosis cálcica aórtica, de troncos supraaórticos y arterias coronarias. Algunos signos de atrapamiento aéreo.